Informe de TC de tórax
Hallazgos: Árbol traqueo-bronquial principal permeable. No se observa imágenes de condensación ni nódulos sospechosos. Bandas atelectásicas en lóbulos inferiores, LM y língula. Superficies pleurales y pericardio sin alteraciones. Corazón de tamaño normal. Grandes vasos mediastínicos de trayecto y calibre normales. Placas de ateroma cálcicas en arco aórtico, aorta descendente y origen de subclavia izquierda. No se observan linfonodos mediastínicos aumentados de tamaño. Hernia hiatal con ascenso de la unión gastro-esofágica, fondo y cuerpo gástrico al tórax. Tiroides aumentada de tamaño a expensas de nódulo hipodensos de hasta 24 mm. Esqueleto torácico sin lesiones de aspecto agresivo. Lesión de densidad adiposa en el espesor del músculo redondo mayor derecho de 59 x 18 mm.
Impresión: Ateromatosis aórtica y de troncos supraaórticos. Hernia hiatal. Bocio multinodular. Lesión de estirpe lipomatosa en el espesor del músculo redondo mayor derecho.